TC de tórax

Hallazgos:
Vía aérea principal permeable. No se observa focos de condensación ni nódulos pulmonares sospechosos. Pequeño quiste pulmonar subpleural en el segmento basal posterior del lóbulo inferior izquierdo 9 mm, inespecífico. No se observa derrame pleural. Superficie pleural lisa. Grandes vasos mediastínicos permeables y de calibre conservado. Corazón con leve crecimiento de la aurícula izquierda. No se observa derrame pericárdico. Linfonodos paracardíacos derechos de 4 mm y linfonodo retrocrural derecho de 8 mm. Esqueleto torácico sin lesiones traumáticas o infiltrativas.

Impresión:
Pequeña adenopatía retrocrural derecha, inespecífica.